Hallazgos: Pulmones moderadamente insuflados. Árbol tráqueo bronquial principal permeables. Múltiples pequeñas opacidades de relleno alveolar parchadas que se ubican de preferencia en segmentos superiores del lóbulo inferior derecho, lóbulo medio y la língula. Pequeñas opacidades nodulares centrolobulillares adyacente a los focos de condensación descritos. Atelectasias subsegmentarias principalmente del lóbulo medio y la língula. No se observan nódulos sospechosos. Leve derrame pleural bilateral, sin signos de loculación, asociado atelectasia pasiva subsegmentaria basales. Corazón de tamaño normal. Pericardio sin alteraciones. Aorta y tronco de la arteria pulmonar de trayecto y calibre normales. Ateromatosis parcialmente calcificada de la aorta torácica con placas hipodensas e irregulares en su superficie. Ateromatosis calcificada de arterias coronarias. Linfonodos mediastínicos e hiliares levemente aumentados de tamaño. Linfoadenopatía pericárdica hasta 11 mm. Esqueleto torácico sin lesiones traumáticas ni infiltrativas evidentes. Catéter venoso yugular derecho con extremo distal en vena cava superior.
Impresión diagnóstica: Pequeños focos de condensación bilateral y signos de bronquiolitis infecciosa. Leve derrame pleural bilateral. Linfonodos hiliares y mediastínicos levemente aumentados de tamaño. Ateromatosis aortica y coronaria.